TOMOGRAFÍA COMPUTADA DE TÓRAX

HALLAZGOS:
Aorta torácica de calibre y trayecto conservados en todos sus segmentos. En la aorta ascendente se identifica pequeña lesión ulcerada focal por un aspecto lateral izquierdo de 3 mm, sin evidencia de complicación. Placas ateroescleroticas mixtas que no determinan estenosis significativa. No se observan imágenes sugerentes de hematomas ni disección. Tronco de la arteria pulmonar de 23 mm de diámetro. Corazón de tamaño normal. Stent metálico y calcificaciones parietales en arterias coronarias Adenopatía con centro hipodenso paratraqueal inferior izquierda de 35 mm y subcarinales de 23 y 13 mm. Superficies pleurales y pericardio sin alteraciones. Árbol traqueo-bronquial principal permeable. No se identifica imágenes de condensación ni nódulos pulmonares mayores de 6 mm. Moderado enfisema centrolobulillar y paraseptal de predominio en lóbulos superiores. Atelectasias subsegmentarias en segmentos basales posteriores Esqueleto torácico sin lesiones infiltrativas.

IMPRESIÓN:
Pequeña úlcera focal en la aorta ascendente, sin evidencia de complicación. Enfermedad ateromatosa aorto- coronaria. Adenopatías mediastínicas. Enfisema pulmonar.